Hallazgos: Examen técnicamente adecuado, con buena opacificación de la arteria pulmonar y sus ramas. No se observan defectos de llene en el árbol arterial pulmonar compatibles con trombos. Tronco de la arteria pulmonar de 21 mm de diámetro. Cámaras cardíacas de tamaño conservado, con relación VD/VI < 1. Pericardio sin alteraciones. Árbol traqueobronquial principal permeable. No se observan focos de condensación ni nódulos pulmonares sospechosos. Opacidades reticulares bibasales, de predominio izquierdo. Opacidades reticulares asociadas a bronquiectasias por tracción en el segmento anterior del lóbulo superior izquierdo. No se observan adenopatías mediastínicas o hiliares. Extensa ateromatosis cálcica aórtica y de vasos supraaórticos. Esqueleto torácico sin lesiones de aspecto agresivo. Nódulo con gruesa calcificación de 9 mm en el tejido mamario derecho. En las porciones visibles del abdomen se identifica signos de cirrosis hepática y trombo hipodenso en el origen del tronco celíaco, con flujo adecuado de sus principales ramas.
Impresión: Examen sin evidencia de tromboembolismo pulmonar. Opacidades reticulares bibasales y bronquiectasias por tracción en el lóbulo superior izquierdo, que pueden estar en contexto de enfermedad pulmonar intersticial. Nódulo calcificado mamario derecho, se sugiere estudio dirigido. Extensa ateromatosis aórtica y de vasos supra aórticos. Cirrosis hepática. Trombo en el origen del tronco celíaco.